Tomografía computada de tórax
Hallazgos: Árbol traqueobronquial principal permeable. Pulmones adecuadamente insuflados, sin imágenes de condensación ni nódulos sospechosos. Superficies pleurales y pericardio sin alteraciones. Corazón de tamaño normal. Ateromatosis coronaria. Aorta elongada. La arteria pulmonar mide 30 mm de diámetro, con relación arteria pulmonar / aorta menor de 1. Aorta torácica con placas ateromatosas parcialmente calcificadas. En el espacio mediastínico prevascular derecho se identifica un nódulo con baja densidad (-2 UH), de 16 mm de diámetro, bien delimitado, sin alteración del tejido adiposo circundante. No se observa adenopatías. Cambios degenerativos en la columna dorsal. Sin lesiones infiltrativas. Hernia hiatal por deslizamiento. En el plano intermuscular paravertebral dorsal derecho se observa una lesión con densidad tejido adiposo, bien delimitada, de aproximadamente 15 cm en su eje craneocaudal.
Impresión diagnóstica: Nódulo mediastínico prevascular derecho, de aspecto quístico. Ateromatosis aortocoronaria. Hernia hiatal. Lesión de estirpe lipomatosa intramuscular paravertebral derecha, puede corresponder a lipoma.